Tomografía computada de tórax

Descripción de hallazgos:
Traquea y vía aérea permeable. Pulmones bien insuflados. No se identifican condensaciones ni nódulos pulmonares evidentes. No se observa derrame pleural ni neumotórax. Arteria pulmonar de calibre normal, mide 2,2 cm. No se identifican imágenes endoluminales vasculares sugerentes de trombosis. Corazón de tamaño normal. No se identifica derrame pericardico. Linfonodo paraesofágico superior de 6 mm, linfonodo prevascular de 7 mm, linfonodos paracardiacos derechos, el mayor de 7 mm. Deformidad en cuña del cuerpo vertebral D12 por aplastamiento de su plataforma superior. No se observa lesión lítica. Hernia hiatal por deslizamiento.

Impresión:
Sin evidencias de extensión intratorácica de su enfermedad de base. Hernia hiatal. Fractura del cuerpo vertebral D12.